Tomografía computada de tórax

Hallazgos:
Árbol tráqueo bronquial principal permeable. No se identifica focos de condensación ni nódulos sospechosos. Atelectasias bibasales y en lóbulo medio. No es observa derrame pleural. Derrame pericárdico laminar. Corazón de tamaño normal. Ateromatosis cálcica de arterias coronarias. Aumento de calibre del tronco de la arteria pulmonar, mide 34 mm. Resto de grandes vasos mediastínicos de calibre y trayecto normales. Calcificaciones parietales marginales de aorta torácica descendente. No se observa linfonodos mediastínicos aumentados de tamaño. Esqueleto torácico sin lesiones traumáticas ni infiltrativas evidentes.

Impresión:
Aumento de calibre de la arteria pulmonar que podría estar en contexto de hipertensión pulmonar. Atelectasias bilaterales. Derrame pericárdico laminar. Ateromatosis aorto-coronaria.